TOMOGRAFÍA COMPUTADA DE TÓRAX

HALLAZGOS:
Árbol tráqueo-bronquial principal permeable. Engrosamiento de las paredes bronquiales. Grandes vasos mediastínicos de trayecto y calibre normal. Placas de ateroma no calcificados en aorta descendente y vasos supraaórticos. Pulmones bien insuflados. Tenues densidades centrolobulillares, particularmente en lóbulos superiores. Nódulo sólido fusiforme de 5 m diámetro en el segmento lateral del lóbulo medio (imagen 167). No se observa linfonodos mediastínicos aumentados de tamaño. Corazón de tamaño normal.Calcificaciones en arterias coronarias. Nódulo tiroideo izquierdo. No observo lesiones óseas de aspecto agresivo.

IMPRESIÓN:
Densidades centrolobulillares compatible con bronquiolitis respiratoria asociada a hábito tabáquico. Pequeño nódulo sólido indeterminado en lóbulo medio, con morfología sugerente de linfonodo intrapulmonar. Enfisema paraseptal leve. Ateromatosis aortica. Nódulo tiroideo.